TC de tórax

Hallazgos:
Arbol tráqueo-bronquial principal permeable. Pequeñas atelectasias subsegmentarias basales izquierdas. No observo signos de condensación. No se observan nódulos, mayor de 3 mm. Superficies pleurales y pericardio sin alteraciones. Corazón de tamaño normal. Grandes vasos mediastínicos de trayecto y calibre normales. No se observa linfonodos mediastínicos aumentados de tamaño. Esqueleto torácico sin lesiones traumáticas ni destructivas.

Impresión:
Pequeñas atelectasias subsegmentarias izquierdas